TC DE TÓRAX

HALLAZGOS:
Vía aérea principal permeable. No se observa imágenes de condensación. Atelectasias subsegmentarias bibasales. En comparación con examen previo persisten nódulos pulmonares bilaterales de distintos tamaños, el mayor de ellos de 14 mm en el segmento basal posterior del lóbulo inferior izquierdo, sin variaciones significativas respecto a examen previo. No se observa derrame pleural ni neumotórax. Grandes vasos mediastínicos de trayecto conservado. La aorta ascendente mide 42 mm. Algunas placas de ateroma parcialmente calcificadas en aorta y arterias coronarias. Cámaras cardíacas de tamaño conservado, con calcificaciones en plano valvular aórtico. Leve derrame pericárdico. Linfonodo subcarinal aumentado de tamaño de hasta 20 mm y subaórtico de 11 mm, sin cambios. Imagen nodular hipodensa adyacente al lóbulo tiroideo izquierdo que mide 16 mm, sin variaciones.

IMPRESIÓN:
Nódulos pulmonares bilaterales compatibles con implantes secundarios, sin variaciones significativas respecto a examen previo. Adenopatía subcarinal y subaórtica sin cambios. Dilatación de la aorta aascendente. Ateromatosis cálcica de aorta y de arterias coronarias. Leve derrame pericárdico sin cambios respecto a examen previo. Nódulo hipodenso adyacente al lóbulo tiroideo izquierdo.